Informe de TC de tórax

Hallazgos:
Árbol traqueo-bronquial principal permeable. Campos pulmonares sin imágenes de condensación. Dos nódulos de hasta 5mm en el lóbulo medio, uno de 4mm en el segmento superior del LID, de carácter indeterminado. Bandas atelectásicas subsegmentarias basal izquierda y lingular. Grandes vasos mediastínicos de trayecto y calibre normales. Conglomerado de adenopatías para esofágicas de hasta 19mm. de mayor tamaño que en examen previo. Adenopatía retrocrural de 8 mm y mediastínica superior izquierda paratraqueal de 13 mm similares al estudio previo. Superficies pleurales y pericardio sin alteraciones. Corazón de tamaño normal. Esqueleto torácico sin lesiones.

Impresión:
Adenopatías paratraqueal superior izquierda, retrocrural y paraesofáicas, estas últimas de mayor tamaño que en examen previo. Nódulos pulmonares de naturaleza indeterminada.